Tomografía computada de tórax
Descripción de hallazgos: El nódulo del segmento anterior del lóbulo superior izquierdo, ha sido resecado. Se observan corchetes metálicos a ese nivel. Persiste un pequeño nódulo paracisural en el lóbulo medio. El halo en vidrio esmerilado que lo rodeaba en TAC previo ha disminuído. Los demás nódulos subcentimétricos no han variado de tamaño. No se han agregado nuevos nódulos pulmonares. Arbol traqueobronquial principal permeable. Estructuras vasculares y mediastínicas sin alteraciones. Cámaras cardiacas de tamaño normal.
Impresión: Control de enfermedad del trofoblasto. No se observa progresión del compromiso intratorácico.